Tomografía computada de tórax
Hallazgos: Árbol traqueo-bronquial principal permeable. Pulmones sin imágenes de condensación ni nódulos sospechosos. Atelectasias subsegmentarias en el LID. Superficies pleurales y pericárdica sin alteraciones. Corazón de tamaño normal. Grandes vasos mediastínicos de trayecto y calibre normales. No se observa linfonodos mediastínicos aumentados de tamaño. Linfonodos hiliares izquierdos de hasta 5 mm. Esqueleto torácico sin lesiones destructivas ni infiltrativas evidentes. Catéter epicutáneo con extremo distal en vena cava superior.
Impresión: Sin hallazgos de significado patológico.